Tomografía computada de tórax
Antecedentes clínicos de sarcoma maxilar operado e irradiado. Se dispone tomografía computada del 2015 para comparar. Hallazgos. Tráquea y bronquios de calibre normal, permeables, con algunas secreciones en el lumen de la tráquea. Pequeños nódulos menores de 4 mm periféricos pulmonares derechos, sin cambios. Persiste opacidad nodular focal subpleural en lóbulo inferior derecho de 12 mm, con leves dilataciones bronquiolares y retracción pleural adyacente, que mide 11 mm en estudio previo. Leve enfisema paraseptal sin cambios. Reborde pleurales lisos. Corazón de tamaño normal. Calcificación de arterias coronarias. Arteria pulmonar de calibre conservado. Aorta de calibre y trayecto normales, con placa ateroma hipodensas en la pared y algunas calcificadas. Ateromatosis en origen de arteria subclavia izquierda que no determina estenosis significativa. No se han agregado adenopatías mediastínicas ni axilares. Persiste linfonodo redondeado paratraqueal inferior derecho de 7 mm y periesofágico de 8 mm, sin variación. No se han agregado lesiones óseas destructivas. Cálculo calcificado en la vesícula biliar de 5 mm no visible en estudio previo. Quistes renales izquierdos.
Impresión: Opacidad pulmonar focal del lóbulo inferior derecho y pequeños nódulos pulmonares derechos, sin variaciones significativas. Leve enfisema pulmonar. Ateromatosis aortocoronaria. Colelitiasis.